Tomografía computada de tórax

Descripción de hallazgos:
Arteria pulmonar permeable, de calibre normal. No se observan defectos de llene sugerentes de tromboembolismo pulmonar. Aorta permeable, de trayecto y calibre normal. Corazón de tamaño normal. Clips de revascularizacion miocárdica. No se observa linfonodos mediastínicos aumentados de tamaño. Árbol tráqueo-bronquial principal permeable. Pulmones bien insuflados, sin imágenes de condensación. Banda atelectásica subsegmentaria basal izquierda. Pequeños nódulos pulmonares de 3 mm en el segmento apical del lóbulo superior derecho, de 4 mm en el segmento lateral del lóbulo medio, de 3 mm en el segmento superior de la língula y de 4 mm en el segmento apicoposterior del lóbulo superior izquierdo adyacente a la cisura. No se observa derrame pleural. Alambres de cerclaje esternal continuos.

Impresión:
Examen sin signos de tromboembolismo pulmonar. Nódulos pulmonares de naturaleza indeterminada.